TC DE TÓRAX

HALLAZGOS:
Árbol tráqueo-bronquial principal permeable. Grandes vasos mediastínicos de trayecto y calibre normal. Pulmones bien insuflados, sin imágenes de condensación ni nódulos. No se observa derrame pleural. No se observa linfonodos mediastínicos aumentados de tamaño. Corazón de tamaño normal con desviación a izquierda secundario a la disminución del diámetro anteroposterior del tórax. Se realiza cálculo de índice de Haller con un valor de 3,88 medido a la altura de T11.

IMPRESIÓN:
Pectus excavatum.